Tomografía computada de tórax
Descripción de hallazgos: Tráquea y bronquios permeables y de calibre conservado. Pequeña opacidad lineal en vidrio esmerilado de 4 mm en el lóbulo superior izquierdo. Bandas lineales de aspecto atelectásico sub segmentarios en los lóbulos inferiores. Leve condensación sub pleural basal posterior bilateral. Grandes vasos de configuración y calibre conservado. Ateroesclerosis aórtica. Corazón de tamaño normal. Linfonodos mediastínicos normales.
Impresión: Pequeña opacidad nodular en el lóbulo superior izquierdo de naturaleza indeterminada. Bandas atelectásicas y leve condensación subpleural en lóbulos inferiores.